Tomografía computada de tórax

Hallazgos:
Árbol traqueo-bronquial principal permeable. No se observa focos de condensación ni nódulos sospechosos. Pequeños nódulos basales izquierdos que no han variado respecto a estudios previos desde 2014, lo que sugiere benignidad. Persisten algunas atelectasias subsegmentarias en ambas bases y ápices pulmonares, lóbulo medio y língula. Patrón de atenuación inhomogénea del parénquima pulmonar, algo mayor hacia el aspecto posterior y basal de ambos campos, inespecífico. Pudiera ser menor ventilación. No se observa derrame pleural ni pericárdico. Corazón de tamaño normal. Calcificaciones coronarias, en anillo mitral y en los velos aórticos. Grandes vasos mediastínicos de calibre y trayecto conservados. Placas ateromatosas calcificadas en la aorta y subclavia derecha. Signos de trombosis venosa crónica yugular interna derecha, sin cambios. No se observa linfonodos mediastínicos mayores de 10 mm. Linfonodos epipericárdico derecho y en ligamento pulmonar paraesofágico izquierdo y paraaórtico derecho de 7 mm, sin cambios. Reservorio de quimioterapia pectoral derecho con extremo distal del catéter en vena cava superior. Esqueleto torácico sin lesiones destructivas. Cambios degenerativos en columna.

Impresión:
Examen sin evidencias de diseminación torácica de primario conocido. Ateromatosis aortocoronaria y de vasos supraaórticos.